Hallazgos:
Válvula aórtica tricúspide, de velos finos no calcificados con apertura sistólica normal. Los diámetros de la raíz aórtica son: Anillo 21 Senos 32 Unión seno tubular 28. La aorta ascendente alcanza un diámetro de 39 mm. No hay imagen de disección, rotura de la íntima ni hematoma mural en aorta ascendente. El arco aórtico alcanza un diámetro de 30 mm en segmento transverso, origen conjunto de tronco dominado y carótida izquierda, existe placas de ateroma de superficie irregular en que compromete el arco y los troncos supraaórticos, provocando estenosis leve de éstos, con buena representación distal. Marcada ateromatosis con placas de superficie irregular en el segmento descendente de la aorta torácica, aunque sin identificar úlcera penetrante. Engrosamiento en forma de semiluna espontáneamente denso del aspecto posteromedial de la aorta descendente torácica, alcanza espesor de 6 mm, sugerente de un hematoma mural. Arterias coronarias de origen convencional, presentando placas de ateroma parcialmente calcificadas, sin lesiones obstructivas proximales. Los diámetros aproximados de la aorta descendente son: Proximal 34 mm, tercio medio 36 mm. Unión toracoabdominal 20 mm. Como hallazgo incidental se encuentra cicatriz de infarto adelgazada antero septal del VI. Derrame pleural izquierdo de escasa cuantía. No hay derrame pericárdico. Ganglio calcificado en el mediastino paratraqueal derecho asociado a granuloma calcificado del lóbulo superior derecho. Tráquea y grandes bronquios permeables. Algunas secreciones adosadas a la pared de la vía aérea. Moderado enfisema pulmonar de predominio en lóbulos superiores. Atelectasia pasiva parcial de lóbulos inferiores mayor a izquierda. Cambios degenerativos en columna dorsal.

Impresión:
Hematoma intramural de aspecto agudo de la aorta descendente torácica. Ateromatosis severa del arco y aorta descendente torácica con placas de superficie irregular, también presentes en origen de troncos supraaórticos. Leve derrame pleural izquierdo. Atelectasias bibasales, enfisema pulmonar significativo. Cicatriz de infarto en territorio de la DA.